Informe de TC de tórax
Hallazgos: Aorta torácica de calibre y trayecto conservados en todos sus segmentos. Presenta algunas placas de ateroma irregulares periféricas hipodensas y otra calcificada en el botón aórtico, no estenosantes. No se observan formaciones aneurismáticas, flaps de disección ni signos de estenosis. La aorta ascendente mide 28 mm. Aorta descendente 25 mm. No se observan defectos de llene en el árbol arterial pulmonar compatibles con trombos. Tronco de la arteria pulmonar de 26 mm de diámetro. Cámaras cardiacas de tamaño conservado, con relación VD/VI < 1. Grandes vasos mediastínicos sin alteraciones. No se observan linfonodos mediastínicos aumentados de tamaño. Densidades metálicas en la región prevascular de hasta 6 mm. Alambres de esternotomía previa, indemnes y continuos. Superficies pleurales y pericardio sin alteraciones. Árbol traqueo-bronquial principal permeable. Pulmones adecuadamente insuflados, opacidad en banda en LSI asociado a signos de disminución de volumen. Esqueleto torácico sin lesiones.
Impresión diagnóstica: Examen sin evidencias de disección aórtica. Opacidad parenquimatosa en banda en LSI de aspecto residual. Ateromatosis aórtica.